Descripción de hallazgos: Árbol traqueo-bronquial con abundantes secreciones y contenido espumoso, que se distribuye hacia los bronquios segmentarios y distales de los segmentos basales y posteriores, con algunos fenómenos de impactación mucosa periféricos. En el nivel T3, se identifica un engrosamiento parietal nodular con realce del aspecto posterolateral izquierdo de la pared traqueal intratorácica, que mide 4 x 14 x 12 mm, y que se encuentra en relación a un marcado engrosamiento parietal heterogéneo e irregular del esófago torácico y cervical, que se extiende por aproximadamente 9 cm de longitud. Opacidades en vidrio esmerilado con múltiples nódulos centrolobulillares, algunos con disposición en árbol en brote, predominantemente en los segmentos basales y posteriores de ambos pulmones, con marcada predominancia en segmentos inferiores derechos. Se acompañan de algunas bronquiectasias y bronquiolectasias, de similar distribución. Algunas imágenes nodulares mal definidas de hasta 8 mm (imágenes 200 y 240). Otros pequeños nódulos pulmonares bilaterales calcificados, benignos. Moderado enfisema centrolobulillar y paraseptal. Algunas bulas subpleurales apicales bilaterales de hasta 33 mm, las que se encuentran en relación a engrosamiento pleuropulmonar apical de aspecto cicatricial, mayor a derecha. No se identifica neumotórax ni derrame pleural. Superficie pericárdica sin alteraciones. Corazón de tamaño normal. Grandes vasos mediastínicos de trayecto y calibre normales. Adenopatías paratraqueales izquierdas, subcarinales y periesofágicas de hasta 11 mm. No se identifica linfonodos hiliares aumentados de tamaño. Esqueleto torácico sin lesiones traumáticas ni infiltrativas evidentes.
Impresión diagnóstica: Engrosamiento parietal del esófago cervical y torácico, con signos de infiltración del aspecto posterolateral izquierdo de la pared de la tráquea torácica. Opacidades en vidrio esmerilado y árbol en brote en segmentos basales y posteriores de los lóbulos inferiores, de aspecto inflamatorio-infeccioso, que sugieren una etiología aspirativa. Nódulos pulmonares bilaterales, de naturaleza indeterminada, que podrían ser también de origen inflamatorio. Moderado enfisema pulmonar y bulas apicales subpleurales bilaterales. Adenopatías mediastínicas.